Informe de TC de tórax

Hallazgos:
Tubo traqueal bien posicionado. Bronquios principales y bronquios segmentarios permeables. Extenso patrón de relleno alveolar multifocal, que compromete la totalidad de ambos lóbulos inferiores, los que se encuentran disminuidos de volumen con bronquios permeables. Moderado derrame pleural en ambas bases pulmonares, sin evidencia de encapsulamiento en este estudio no contrastado. En cuanto a lóbulos superiores estos presentan opacidad en vidrio esmerilado parcheadas. Bullas subpleurales en ambos vértices pulmonares. Vía venosa yugular derecha con extremo distal en vena cava superior. Sonda enteral por esófago torácico con extremo distal dirigido hacia abdomen. No observo neumotórax ni neumomediastino. El corazón y los grandes vasos son de calibre y trayecto normales. Linfonodos mediastínicos paratraqueales y subcarinales no confluentes levemente aumentados de tamaño.

Impresión:
Extensa neumonía multifocal con mayor compromiso de lóbulos inferiores. Derrame pleural bilateral moderado, atelectasia pasiva parcial de lóbulos inferiores con bronquios permeables. Adenopatías mediastínicas posiblemente reactivas. Leve enfisema paraseptal en lóbulos superiores.